Tomografía computada de tórax

Hallazgos:
Árbol traqueo-bronquial principal permeable. Sin imágenes de condensación. Nódulos calcificados de aspecto residual en ambos campos, sin cambios. No se evidencia nódulos sospechosos. Bandas atelectásicas bibasales, lingulares y del LM. Leve derrame pleural derecho. Cambios en mediastino por cirugía de revascularización miocárdica. Alambres de esternotomia continuos. Corazón de tamaño normal. Calcificaciones en arterias coronarias. Aorta y arteria pulmonar de calibre y trayecto habitual. Ateromatosis aortica y de vasos supra-aórticos. Estenosis significativa de la vena cava superior, craneal a la desembocadura de la ácigos, con abundante flujo colateral venoso paravertebral y mediastínico, con drenaje a través de la ácigos a la cava superior distal, sin cambios. La vena innominada es de pequeño calibre. Imagen osteoblástica mal definida en el 7° arco costal posterior derecho de hasta 11 mm y otra más pequeña adyacente, de naturaleza indeterminada, sin cambios respecto a estudio previo. Secuela de fractura en el segundo arco costal anterior izquierdo. Reservorio de quimioterapia en región pectoral derecha con su extremo distal en aurícula derecha. Marcapasos en región pectoral izquierda con sus electrodos en aurícula y ventrículo derechos.

Impresión:
Derrame pleural leve derecho, no presente en examen previo. Estenosis de la vena cava superior, con flujo venoso colateral sin cambios. Ateromatosis aorto-coronaria y de vasos supraaorticos. Lesiones osteoblasticas en el 7° arco costal posterior derecho de naturaleza indeterminada, sin cambios significativos respecto a estudio previo.